Informe de TC de tórax
Hallazgos: Árbol traqueo - bronquial principal permeable. Engrosamiento bronquial parietal perihiliar, asociado a bronquiectasias, algunas de aspecto arrosariado. En el parénquima pulmonar se observa un patrón predominantemente en vidrio esmerilado difuso, asociado a opacidades nodulares centrolobulillares bilaterales, engrosamiento septal inter e intralobulillar y algunas bronquioloectasias por tracción principalmente en lóbulos medio y lingular. Al comparar con estudio previo ha aumentado el vidrio esmerilado y las opacidades nodulares. Enfisema paraseptal y centrolobulillar de predominio en lóbulos superiores, con leve aumento en la base izquierda. Elementos de sutura y engrosamiento pleural secundario en cara lateral del segmento anterior del lóbulo superior derecho. Pericardio sin alteraciones. Corazón de tamaño normal. Grandes vasos mediastínicos de trayecto y calibre normales. Se observa conglomerado de adenopatías hiliares derechas que miden aproximadamente 37 x 20 mm. Además se observan adenopatías hiliares izquierdas, paratraqueales inferiores derechas, paraaórticas la mayor de ellas de 13 mm. Estas son de mayor tamaño que en estudio anterior. Esqueleto torácico sin lesiones destructivas. Bazo accesorio.
Impresión: Enfermedad pulmonar difusa fibrosante, con patrón inconsistente con UIP, con características de neumonitis por hipersensibilidad crónica, con signos de reagudización. Adenopatías hiliares y mediastínicas de aspecto inflamatorio, con mayor probabilidad reactivo.